Tomografía computada de tórax
Hallazgos: Tráquea y bronquios principales permeables. Persiste sin cambios de tamaño el nódulo en vidrio esmerilado observado en el segmento apical del lóbulo superior derecho, midiendo 7-8 mm. No se identifica otras lesiones nodulares en ambos campos pulmonares. Imágenes “en vidrio esmerilado” en aspecto medial de ambas bases pulmonares, de aspecto inespecífico. No se identifica derrame pleural. Corazón de tamaño conservado. No se observa derrame pericárdico. Aorta de calibre habitual, con algunas placas de ateroma calcificadas a nivel del arco. No se identifican linfonodos mediastínicos aumentados de tamaño. Incidentalmente, se identifica defectos de llenado en segmentos de la arteria pulmonar derecha, específicamente en la bifurcación para los segmentos basales lateral y posterior del lóbulo inferior derecho.
Impresión diagnóstica: Imágenes compatibles con TEP en los segmentos mencionados del lóbulo inferior derecho. Nódulo en vidrio esmerilado que impresiona sin cambios significativos respecto a examen previo.